TOMOGRAFÍA COMPUTADA DE TÓRAX
HALLAZGOS: Vía aérea principal permeable. No se observa imágenes de condensación. Bandas atelectásicas en el lóbulo inferior derecho. Pequeños nódulos pulmonares bilaterales subpleurales de hasta 3 mm. No se observa derrame pleural. Grandes vasos mediastínicos de calibre conservado, con escasas placas de ateroma parietales aórticas. Corazón de tamaño normal. Calcificaciones en arterias coronarias. Linfonodos mediastínicos de tamaño normal. Aumento de tamaño de la glándula tiroides, con un nódulo hipodenso de 23 mm en el lóbulo izquierdo.
IMPRESIÓN: Ateromatosis cálcica aórtica y de arterias coronarias. Bocio nodular.